TOMOGRAFÍA COMPUTADA DE TÓRAX
DESCRIPCIÓN DE HALLAZGOS: Examen técnicamente adecuado, con buena opacificación de la arteria pulmonar y sus ramas. No se observan defectos de llene en el árbol arterial pulmonar compatibles con trombos. Tronco de la arteria pulmonar de 25 mm de diámetro. Grandes vasos mediastínicos sin alteraciones. No se observan linfonodos mediastínicos aumentados de tamaño. Superficies pleurales y pericardio sin alteraciones. No se identifica la rama bronquial para el lóbulo inferior izquierdo. El resto del árbol traqueo-bronquial principal permeable. Pulmones con múltiples opacidades pulmonares bilaterales mayor en la base pulmonar derecha y en el segmento ápico posterior del LSI y áreas con densidad de vidrio esmerilado en el lóbulo medio e inferior derecho y lóbulo superior izquierdo. Imagen compatible con atelectasia completa del LII. TET a 4 cm de la carina. Catéter venoso que ingresa por vena subclavia izquierda con su extremo distal en vena cava superior. Esqueleto torácico sin lesiones evidentes.
IMPRESIÓN DIAGNÓSTICA: Múltiples opacidades pulmonares bilaterales compatibles con focos contusos. Imagen compatible con atelectasia completa del LII.